TOMOGRAFÍA COMPUTADA DE TÓRAX
HALLAZGOS: Tráquea y bronquios principales permeables. No se identifican focos de condensación ni nódulos pulmonares. Tampoco se observa derrame pleural ni pericárdico. Corazón de tamaño normal. Grandes vasos mediastínicos permeables y de calibre conservado. Ateromatosis aórtica y del origen de los vasos supraaórticos, parcialmente calcificada. Todo el trayecto de la vena ácigos se observa hipodenso, de forma difusa, sin clara imagen de trombosis endoluminal, probablemente aún no se encuentra contrastada. No se identifican linfonodos mediastínicos mayores a 10 mm. Nódulo tiroideo derecho de 13 mm. Lesiones escleróticas de hasta 13 mm en los arcos costales laterales izquierdos (3°, 4° y 5°) de aspecto no agresivo. Lesión hipodensa focal de 11 mm en la porción glenoidea de la escápula izquierda. Cambios degenerativos de la columna dorsal.
IMPRESIÓN: Saluda